TC de tórax
Descripción de hallazgos: Árbol tráqueo-bronquial principal permeable. Nódulo pulmonar en el segmento basal posterior izquierdo de 4 mm sin cambios respecto a estudio previo. Leve enfisema paraseptal sin variación. Grandes vasos de trayecto y calibre conservados. Superficies pleurales y pericardio sin alteraciones. Corazón de tamaño normal. No se observan linfonodos hiliares ni mediastínicos mayores a 10 mm. Esqueleto torácico sin lesiones destructivas.
Impresión: Pequeño nódulo pulmonar basal izquierdo sin cambios respecto a estudio previo. Nódulos tiroideos sin cambios.